TC de tórax

Hallazgos:
Tráquea y bronquios principales de calibre conservado, permeables. Leve engrosamiento bronquial. Micronódulos difusos en vidrio esmerilado con distribución centrolobulillar, de predominio en los lóbulos superiores y vidrio esmerilado parcheado también difuso. Patrón en mosaico pulmonar bilateral, con algunos lobulillos de atrapamiento aéreo. Estos hallazgos estaban presentes en cortes basales de tórax de tomografía de abdomen de enero de 2018. No se observa focos de condensación. Imágenes quísticas aéreas aisladas en el pulmón derecho. No se observa nódulos sospechosos. No se observa derrame pleural. Grandes vasos mediastínicos de calibre y trayecto conservado. Linfonodos mediastínicos menores de 10 mm. Corazón de tamaño conservado. No se observa derrame pericárdico. Esqueleto torácico sin lesiones traumáticas ni destructivas. Aerobilia, con signos de derivación bilio - digestiva.

Impresión:
Enfermedad pulmonar difusa no fibrosante caracterizada por vidrio esmerilado difuso bilateral. Entre los diagnósticos diferenciales considerar neumonitis por hipersensibilidad subaguda. Parece menos probable etiología inflamatoria - infecciosa. Indispensable controlar.